Informe de TC de tórax
Hallazgos: Tráquea y bronquios permeables, de calibre conservado. Parénquima pulmonar de estructura normal, sin focos de condensación ni nódulos mayores de 3 mm. No se observa derrame pleural. Grandes vasos de trayecto y calibre conservado. Pequeña calcificación en la arteria descendente anterior. Corazón de tamaño normal. Pericardio sin alteraciones. Linfonodos hiliares y mediastínicos de tamaño normal. No se identifica lesiones óseas.
Impresión: Ateroesclerosis coronaria.